Hallazgos:
Adecuado contraste de la arteria pulmonar y sus ramas. No se observa defectos de llene sugerentes de trombos. Tronco arterial pulmonar de calibre normal, mide 26 mm. Corazón de tamaño normal. No se observa derrame pericárdico. Aorta torácica de calibre normal, permeable. Extenso derrame pleural izquierdo, con densidad de agua, determina atelectasia casi completa del pulmón izquierdo y desplazamiento del mediastino hacia la derecha, los vasos pulmonares izquierdos están disminuidos de calibre, especialmente las venas pulmonares izquierdas, filiformes. Hay pérdida del plano adiposo extrapleural asociado. Moderado derrame pleural derecho, con densidad de agua y sin signos de complicación. Adenopatías paracardíacas izquierdas, paratraqueales superiores e inferiores derechas, axilares y subcarinales de hasta 14 mm. Vía aérea principal permeable. Porciones visibles del parénquima pulmonar derecho, sin alteraciones. Esqueleto torácico sin lesiones infiltrativas. Fusión de parte quinto arco costales posteriores izquierdos. Extensa masa sólida hipovascular retroperitoneal, que envuelve las estructuras vasculares superiores del abdomen, no caracterizable en este estudio. Ascitis.

Impresión:
Sin evidencias de tromboembolismo pulmonar. Masa retroperitoneal de aspecto neoplásico. Extenso derrame pleural izquierdo y moderado a derecha, posiblemente secundario. Adenopatías mediastínicas.